TC de tórax

Descripción de hallazgos:
Se ha instalado una endoprótesis en el esófago con extremo proximal a la altura de la clavícula y distal a la altura de la orejuela de la aurícula izquierda, ubicándose en relación al orificio de la perforación. El esófago y la prótesis se observan permeables. Hay una sonda enteral avanzada al abdomen. En el mediastino persiste una colección adyacente a la pared del esófago que presenta actualmente mayor cantidad de gas y menor cantidad de líquido que en el estudio anterior. Aumento de densidad del tejido adiposo del mediastino y persiste también el trayecto descrito hacia la región cervical izquierda en el estudio anterior, con edema en relación al músculo esterno-cleidomastoídeo izquierdo. No se observa aparición de otras colecciones. Grandes vasos y corazón sin cambios. Bandas atelectásicas bilaterales. Leve derrame pleural bilateral.

Impresión:
Endoprótesis esofágica. Colecciones mediastínicas de menor contenido líquido que en estudio previo. Cambios inflamatorios y trayecto hacia la región cervical izquierda sin variaciones significativas. Leve derrame pleural bilateral y condensación atelectásica asociada.